Informe de TC de tórax
Hallazgos: Examen técnicamente adecuado, con buena opacificación de la arteria pulmonar y sus ramas. No se observan defectos de llene en el árbol arterial pulmonar compatibles con trombos. Tronco de la arteria pulmonar de 28 mm de diámetro. Cámaras cardiacas de tamaño conservado, con relación VD/VI < 1. Grandes vasos mediastínicos de calibre habitual, permeables. Ateromatosis aórtica y de vasos supraaórticos. No se observan linfonodos mediastínicos aumentados de tamaño. Pericardio sin alteraciones. No se observa derrame pleural. Prominente hernia diafragmática posterior izquierda. Árbol traqueo-bronquial principal permeable. Sin imágenes de condensación ni nódulos sospechosos mayores de 6 mm. atelectasias subsegmentarias en segmentos basales posteriores. Esqueleto torácico sin lesiones infiltrativas evidentes.
Impresión: Examen sin evidencias de tromboembolismo pulmonar. Ateromatosis aórtica y de vasos supraaórticos. Hernia diafragmática posterior izquierda.